TC de tórax
Hallazgos: Se logra adecuado contraste a nivel de arteria pulmonar y ramas segmentarias. No se observan defectos de llene sugerentes de trombos. Arteria pulmonar a nivel de la bifurcación de calibre normal, mide 25 mm. Cámaras cardiacas de tamaño normal, sin desviación de septo y con relación VD/VI menor a 1. Árbol tráqueo-bronquial principal permeable. Grandes vasos mediastínicos de trayecto y calibre normal. Opacidades sugerentes de atelectasias subpleurales posteriores bilaterales. No se observa focos de condensación. No se idenifica derrame pleural ni pericárdico. No hay linfonodos mediastínicos aumentados de tamaño. Esqueleto torácico sin lesiones destructivas evidentes.
Impresión diagnóstica: Examen sin evidencia de tromboembolismo pulmonar.